INFORME DE TC DE TÓRAX

DESCRIPCIÓN DE HALLAZGOS:
Vía aérea principal permeable. No se observa condensaciones. Cisura accesoria en el lóbulo inferior derecho. Pequeño nódulo en vidrio esmerilado en el segmento apical del lóbulo superior derecho de 4 mm (imagen 60) y de 2 mm en el segmento anterior del lóbulo superior derecho (imagen 101), ambos sin variaciones. No se observa derrame pleural. Grandes vasos mediastínicos permeables y de calibre conservado. Leve dilatación de arterias bronquiales desde la aorta descendente proximal hasta 3,3 mm. Corazón de tamaño normal, no se observa derrame pericárdico. Linfonodos mediastínicos de tamaño normal. Reservorio quimioterapia en hemitórax anterior derecho con extremo distal de catéter en vena cava superior. No se observa lesiones óseas destructivas.

IMPRESIÓN:
Pequeños nódulos pulmonares del lóbulo superior derecho, sin cambios. Leve dilatación de arterias bronquiales.